TC de tórax
Hallazgos: Árbol tráqueo-bronquial principal permeable. Grandes vasos mediastínicos de trayecto y calibre normal. Aumento leve de tamaño difuso de la glándula tiroides. Pulmones bien insuflados, sin imágenes de condensación. No se observan nódulos sospechosos. No se observa derrame pleural. No se observa linfonodos mediastínicos aumentados de tamaño. Corazón de tamaño normal. Esqueleto torácico sin lesions.
Impresión diagnóstica: Estudio sin evidencia de diseminación torácica.